Tomografía computada de tórax

Descripción de hallazgos:
Se obtiene contraste adecuado de la arteria pulmonar y sus ramas. El tronco de la arteria pulmonar se observa calibre dentro de rangos normales pero de mayor diámetro que la aorta ascendente. Aumento de tamaño de las cámaras cardíacas a derecha. Relación ventrículo derecho ventrículo izquierdo mayor a 1. No se identifica defectos de llene sugerentes de trombo en ramas arteriales hasta nivel segmentario. Insuflación pulmonar adecuada. No se observa focos de condensación. No se observa derrame pleural. Derrame pericárdico laminar.

Impresión diagnóstica:
Signos sugerentes de hipertensión pulmonar y sobrecarga del ventrículo derecho. No se observa signos de tromboembolismo pulmonar.